TC DE TÓRAX

DESCRIPCIÓN DE HALLAZGOS:
Árbol traqueo-bronquial principal permeable No se observa imágenes de condensación. Nódulo ubicado en el segmento posterior del LSD de mayor tamaño que en examen previo (imagen 44), mide 4 mm y medía 3 mm. Han aparecido dos nódulos pulmonares a derecha, uno alargado subpleural en el segmento posterior de lóbulo superior de 6 mm (imagen 56) y otro de 3 mm en el segmento superior del lóbulo inferior (imagen 76). Nódulos pulmonares descritos previamente en el segmento superior del LII y subpleural del segmento basal posterior del LID no caracterizables, por derrame pleural. Bandas atelectasicas subsegmentarias en el segmento posterior del LSD y bibasales de mayor cuantía a izquierda, Derrame pleural bilateral, laminar a derecha y leve a izquierda asociado a atelectasias pasivas. Corazón de tamaño normal, leve cantidad de líquido pericárdico, sin cambios significativos. Grandes vasos mediastínicos de calibre y trayecto normales, permeables. No se observa linfonodos aumentados de tamaño en el mediastino. No se observan lesiones traumáticas ni destructivas en el esqueleto torácico. Reservorio de quimioterapia en pared torácica derecha con extremo distal del catéter en vena cava superior.

IMPRESIÓN DIAGNÓSTICA:
Nódulo pulmonar en el LSD de mayor tamaño que en examen previo y dos pequeños nódulos pulmonares derechos de reciente aparición. Derrame pleural bilateral. Leve derrame pericárdico, sin cambios. Ateromatosis cálcica aórtica.